TC de tórax
Descripción de hallazgos: Árbol tráqueo-bronquial principal permeable. Enfisema pulmonar centrolobulillar y paraseptal visible en la región media y superiores. No se observa imágenes de condensación. Nódulo sólido en el segmento posterior del lóbulo superior derecho, de 6 mm (imagen 49). Se observan otras opacidades nodulares y un granuloma cálcico izquierdo de aspecto benigno. No se observa derrame pleural. Grandes vasos de trayecto normal. Tronco de la arteria pulmonar mide 30 mm de diámetro. Aorta y coronarias con calcificaciones parietales. Corazón de tamaño normal. No se observa derrame pericárdico. No se observan linfonodos hiliares o mediastínicos aumentados de tamaño. Masa en el mediastino superior y posterior, lateralizada a izquierda, que mide 44 x 42 x 58 mm en sus diámetros transverso, postero-superior y longitudinal, , redondeada , bien delimitada, con pequeñas calcificaciones y heterogénea con uso de contraste. La lesión se encuentra adyacente a los cuerpos vertebrales y en contacto éstos. Rechaza las estructuras vecinas, sin signos de invasión. No se observa lesiones óseas traumáticas ni destructivas. En cortes axiales de hemiabdomen superior, no se observan adenopatías retroperitoneales, ascitis, ni nódulos suprarrenales. Quistes hepáticos de hasta 70 mm de diámetro,
Impresión: Masa mediastínica postero-superior lateralizada a izquierda. Por su ubicación y características puede corresponder a un tumor de origen neurogénico. Enfisema pulmonar. Nódulo pulmonar derecho de naturaleza indeterminada. Ateromatosis aórtica y coronaria, calcificaciones en la válvula aórtica.